Informe de TC de tórax
Hallazgos: Árbol traqueo bronquial principal permeable. No se evidencian imágenes de condensación pulmonar. En el lóbulo inferior izquierdo se evidencia un nódulo de 10 mm de morfología bilobulada, que presenta aumento de la captación de contraste desde 80 UH en fase sin contraste hasta 120 UH a los 3 mm. No han aparecido nuevas lesiones nodulares. Grandes vasos mediastínicos de calibre y trayecto conservado. Cámaras cardíacas de adecuada amplitud, de tamaño normal. No se evidencian adenopatías mediastínicas. No hay signos de derrame pleural ni neumotórax.
Impresión: Nódulo pulmonar basal izquierdo sin cambios de morfología ni tamaño al comparar con previo, que capta contraste EV, de naturaleza indeterminada. Los otros nódulos tampoco presentan variaciones